TC de tórax

Descripción de hallazgos:
Tráquea y bronquios permeables, de calibre conservado. Numerosos nódulos y masas pulmonares cavitadas distribuidas al azar en ambos campos, de mayor tamaño en los lóbulos inferiores hacia los segmentos mediales. Algunos nódulos no se observan cavitados y otros presentan broncograma aéreo en su interior. Aumento de atenuación en vidrio esmerilado y de distribución central bilateral. No se observa derrame pleural. Grandes vasos mediastínicos de trayecto normal. Aumento de calibre de la aorta ascendente, mide 41 mm. Placas de calcio en la pared aórtica. Corazón de tamaño normal. Leve cantidad de líquido pericárdico. Linfonodos mediastínicos levemente aumentados de tamaño, en particular paratraqueal. Linfonodos hiliares aumentados de tamaño. No se observan adenopatías supraclaviculares o axilares. No se observan lesiones óseas destructivas.

Impresión:
Masas y nódulos cavitados bilaterales con el contexto clínico corresponden a una embolía séptica o neumonía por hongos. Aumento de calibre de la aorta ascendente.